INFORME DE TC DE TÓRAX

HALLAZGOS:
Tráquea y bronquios principales permeables. Impactaciones mucosas en segmentos basales de lóbulos inferiores. Focos de condensación en los segmentos basales de ambos lóbulos inferiores y segmento posterior del lóbulo superior derecho. Opacidad reticular periférica bilateral que predomina en lóbulos inferiores asociada a algunas bronquiolectasias por tracción, mayor en las bases, sin panal como rasgo predominante, con algunas osificaciones dendritiformes bibasales. Algunas bandas cicatriciales en lóbulos superiores. Enfisema paraseptal substancial y moderado centrolobulillar. Bullas en el lóbulo superior izquierdo, la mayor de 45 mm. No se observa derrame pleural. Pequeñas calcificaciones pleurales basales derechas. Corazón aumentado de tamaño, a expensas del VI. Pericardio sin alteraciones. Grandes vasos mediastínicos de calibre conservado. Placa de ateroma calcificadas aórticas, vasos supraaórticos y en arterias coronarias. No se observan adenopatías mediastínicas. Espondilosis dorsal. No se observan lesiones óseas destructivas en el esqueleto torácico. Pequeño nódulo hepático hipodenso de aspecto quístico en el segmento VII.

IMPRESIÓN:
Focos de condensación bilaterales, compatibles con neumonía multifocal. Enfisema asociado a fibrosis pulmonar. Dilatación ventricular izquierda. Ateromatosis aórtica, coronaria y supraaórticas calcificadas.